Informe de TC de tórax
Hallazgos: Examen técnicamente adecuado, con buena opacificación de la arteria pulmonar y sus ramas. Defecto de llene en rama de arteria pulmonar subsegmentaria del segmento lateral del lóbulo inferior izquierdo. Tronco de la arteria pulmonar de 27 mm de diámetro. Cámaras cardiacas de tamaño conservado, con relación VD/VI < 1. Grandes vasos mediastínicos sin alteraciones. No se observan linfonodos mediastínicos aumentados de tamaño. Superficies pleurales y pericardio sin alteraciones. Árbol traqueo-bronquial principal permeable. Pulmones adecuadamente insuflados, sin imágenes de condensación ni nódulos mayores de 5 mm.. Imagen focal esclerótica de 4 mm en la costilla derecha, de aspecto inespecífico.
Impresión diagnóstica: Tromboembolismo pulmonar subsegmentario izquierdo, sin evidencia de sobrecarga ventricular derecha.